Tomografía computada de tórax
Hallazgos: Vía aérea central permeable con algunas secreciones en su interior. Pulmones bien insuflados. Se aprecian algunas bandas atelectásicas bibasales, una en el lóbulo medio. Condensación en el segmento anterior del lóbulo superior derecho con broncograma, adyacente al pseudoaneurisma. Quiste en el segmento posterior del lóbulo inferior izquierdo de 15 mm sin cambios respecto a examen anterior. No se observa derrame pleural ni neumotórax. Ha aparecido un pequeño nódulo de naturaleza indeterminada en el segmento ápico-posterior izquierdo de 4 mm. Hacia inferior se observa otro pequeño nódulo de similares características. Otro nódulo también indeterminado de 3 mm subpleural en el segmento ápico-posterior izquierdo. Persiste un pseudo aneurisma retro-esternal que está en relación a un puente aórtico coronario derecho que ha aumentado de tamaño. Mide 71 x 37 x 64 mm. Clips metálicos de sutura esternal. En relación al trombo en la orejuela en la aurícula derecha impresiona persistir dada la presencia de una imagen espontáneamente densa a este nivel. Linfonodos mediastínicos levemente aumentados en número, todos de tamaño menor a 10 mm.
Impresión diagnóstica: Pseudoaneurisma retroesternal en relación a puente aórtico-coronario que muestra un leve crecimiento de tamaño en relación a examen previo. Pequeño foco de condensación periférico en el lóbulo superior derecho. Resto del examen sin cambios significativos que consignar.